TC de tórax

Hallazgos:
Tráquea y bronquios principales permeables. Engrosamiento difuso de las paredes bronquiales. En el parénquima pulmonar no se observa nódulos, ni masas pulmonares, escasas áreas parcheadas de disminución de la atenuación con aspecto de atrapamiento aéreo. Bula supleural de 10 mm en segmento posterior del lóbulo superior izquierdo. No hay derrame pleural. La aorta y la arteria pulmonar son de calibre normal, placas ateromatosas calcificadas en el arco aórtico. Corazón de tamaño normal. No hay derrame ni engrosamiento del pericardio. No se observan adenopatías mediastínicas.

Impresión:
Leve alteración bronquial difusa asociada a áreas de atrapamiento aéreo.